Descripción de hallazgos: Árbol traqueo-bronquial principal permeable. Pulmones hipoinsuflados, con artefacto de movimiento lo que imposibilita la correcta evaluación del parénquima pulmonar. No se observan imágenes de condensación ni nódulos. Superficies pleurales y pericardio sin alteraciones. Corazón de tamaño normal. Calcificaciones en válvula mitral. Grandes vasos mediastínicos de trayecto algo tortuoso y calibre normal. Ateromatosis cálcica en arco aórtico y aorta descendente. No se observan linfonodos mediastínicos aumentados de tamaño. Esqueleto torácico sin lesiones traumáticas ni infiltrativas evidentes. disminución de altura de los discos intervertebrales dorsales en forma multisegmentaria, asociado a esclerosis de las plataformas vertebrales y osteofitos hacia el borde anterior del cuerpo vertebral. Tiroides heterogénea, con una imagen pseudonodular a derecha. En cortes superiores de abdomen, se evidencia filtro de vena cava in situ.
Impresión diagnóstica: Ateromatosis aórtica. Calcificaciones en válvula mitral. Nodulo tiroideo derecho. Evaluar con ecografia.